TC de tórax

Hallazgos:
Tubo traqueal en la carina insinuado hacia el bronquio fuente derecho. Atelectasia del lóbulo inferior derecho y el lóbulo medio. Moderado derrame pleural derecho asociado a neumotórax que forman un nivel hidroaéreo. En el espesor del derrame se observan algunos lóculos de neumotórax pequeños. Con uso de contraste endovenoso se demuestra engrosamiento pleural. No se observa derrame pleural izquierdo. No se visualizan nódulos pulmonares. Grandes vasos de configuración y calibre normal. Vía venosas con extremo en vena cava. No se observa linfonodos hiliares o mediastínicos aumentados de tamaño.

Impresión:
Moderado hidroneumotórax derecho tabicado. Atelectasia del lóbulo medio y el lóbulo inferior derecho secundario. Tubo traqueal en la carina insinuado hacia el bronquio fuente derecho.